Informe de TC de tórax
Hallazgos: Árbol traqueo-bronquial principal permeable. Pulmones sin imágenes de condensación. Nódulo de 5 mm en el segmento apical de lóbulo superior derecho (imagen 81). Atelectasias subsegmentarias en el lóbulo medio. Superficies pleurales y pericardio sin alteraciones. Corazón de tamaño normal. Grandes vasos mediastínicos de trayecto y calibre normales. Ateromatosis cálcica aórtica y de troncos supraaórticos. No se observa linfonodos mediastínicos aumentados de tamaño. Acuñamiento del cuerpo vertebral T6. Quistes simples renales bilaterales de hasta 17 mm.
Impresión diagnóstica: Pequeño nódulo pulmonar del lóbulo superior derecho de naturaleza indeterminada. Ateromatosis cálcica aórtica y de troncos supra aórticos. Acuñamiento vertebral dorsal.